Hallazgos: Árbol traqueo-bronquial principal permeable. Engrosamiento bronquial difuso e impactaciones mucosas en bronquios segmentarios y subsegmentarios, especialmente en lóbulo superior derecho y lóbulo medio. Pequeños focos de relleno alveolar periféricos en el segmento lateral del lóbulo medio, asociado a tenues nódulos centrolobulillares. Atelectasias subsegmentarias en lóbulo medio, lóbulo superior izquierdo y lóbulos inferiores. Leve enfisema paraseptal y centrolobulillar. Nódulos yuxtacisurales poligonales en el segmento apical del lóbulo inferior izquierdo (imagen 135) y en el segmento posterior del lóbulo superior derecho (imagen 109) con aspecto de linfonodos pulmonares. No se observa derrame pleural ni neumotórax. Leve engrosamiento pleural apical bilateral. Corazón de tamaño normal. No se observa derrame pericárdico. Grandes vasos mediastínicos de trayecto y calibre conservados. Ateromatosis calcificada aórtica y en el origen de los vasos supraaórticos. No se observa linfonodos hiliares ni mediastínicos aumentados de tamaño. Esqueleto torácico sin lesiones óseas traumáticas ni destructivas.
Impresión diagnóstica: Pequeños focos de relleno alveolar y nódulos centrolobulillares en lóbulo medio, sugerentes de compromiso inflamatorio-infeccioso. Leve enfisema pulmonar. Ateromatosis calcificada aórtica y en el origen de los vasos supraaórticos.